Hallazgos:
Árbol traqueo bronquial principal permeable. No se observan focos de condensación ni nódulos pulmonares mayores de 5 mm. Pequeño quiste de 9 mm en segmento apical del lóbulo superior derecho. Finas bandas atelectásicas subsegmentarias bibasales. Fenómenos hipoventilatorios de los segmentos basales posteriores, se revierte parcialmente en prono. Superficie pleural y pericardio sin alteraciones. Dilatación del tronco de la arteria pulmonar, a 35 mm. El resto de los vasos mediastínicos presentan calibre y trayecto normales. Corazón de tamaño normal. Linfonodos mediastínicos de tamaño conservado. Sonda enteral con extremo distal del estómago. Esqueleto torácico sin alteraciones.

Impresión:
Examen sin evidencia de neoplasia torácica. Signos de hipertensión pulmonar. Atelectasias subsegmentarias bibasales.